Informe de TC de tórax

Descripción de hallazgos:
Árbol traqueo-bronquial principal permeable. Pulmones sin imágenes de condensación ni nódulos sospechosos. Pleura y pericardio sin alteraciones. Corazón de tamaño normal. Grandes vasos mediastinicos de calibre y tamaño conservado. Las adenopatías retrocrurales han disminuido de tamaño siendo menores a 10 mm en este control. No se observan linfonodos mediastínicos aumentados de tamaño. Esqueleto torácico sin lesiones traumáticas ni infiltrativas evidentes.

Impresión:
Disminución significativa de tamaño de adenopatías retrocrurales respecto a estudio previo.